INFORME DE TC DE TÓRAX
DESCRIPCIÓN DE HALLAZGOS: Árbol traqueo-bronquial principal permeable. Bronquiectasias cilíndricas de predominio en los lóbulos inferiores. Pulmones sin focos de condensación. Pequeñas atelectasias subsegmentarias bilaterales. Opacidades lineales y nodulares levemente retráctiles del lóbulo superior izquierdo, de aspecto secuelar. Nódulos sólidos que impresionan de base pleural de 9 mm en el segmento posterior basal del LID (imagen 263), de 8 mm adyacente a la língula (imagen 165) y de 7 mm adyacente al segmento superior del LII (imagen 170). Sin derrame pleural ni pericárdico. Corazón de tamaño normal. Grandes vasos mediastínicos de trayecto y calibre normales. Ateromatosis aortocoronaria difusa. Tronco de la arteria pulmonar mide 23 mm de calibre. No se observan linfonodos mediastínicos aumentados de tamaño. Esqueleto torácico sin lesiones destructivas evidentes. Pequeñas calcificaciones mamarias bilaterales.
IMPRESIÓN: Bronquiectasias cilíndricas bilaterales de predominio en los lóbulos inferiores. Nódulos sólidos bilaterales que impresionan de base pleural, de naturaleza indeterminada. Opacidades lineales y nodulares retractiles en el lóbulo superior izquierdo, de aspecto secuelar. Ateromatosis aortocoronaria difusa.